TC de tórax
Descripción de hallazgos: Insuficiente insuflación pulmonar determinada por areas parenquimatosas parqueadas en vidrio esmerilado y colapso de la pared posterior de la tráquea. Arbol traqueo-bronquial principal permeable. No se observan imágenes de condensación ni nódulos. Superficies pleurales y pericardio sin alteraciones. Corazón levemente aumentado de tamaño. Grandes vasos mediastínicos de calibre y trayecto conservados. Placas de ateroma calcicas marginales en arco aórtico y aorta descendente. Linfonodos mediastínicos de tamaño normal. Esqueleto torácico sin lesiones. Se observa tiroides aumentada de tamaño en forma difusa con una lesion focal heterogenea de 12 mm en el tercio inferior del lóbulo izquierdo. Incidentalmente se observa líquido libre y escaso neumoperitoneo en segmentos visibles de abdomen evaluados en examen de abdomen y pelvis.
Impresión diagnóstica: Ateromatosis aórtica. Cardiomegalia. Los hallazgos descritos en relaci{on a la glándula tiroides se sugieren estudiar en forma dirigida.